HALLAZGOS: Árbol tráqueo bronquial principal permeable. No se identifica focos de condensación ni nódulos pulmonares sospechosos. Derrame pleural leve a izquierda, laminar a derecha, asociado a atelectasias pasivas de los segmentos basales posteriores. Pericardio sin alteraciones. Corazón de tamaño normal. Presencia de tejido tímico normal en mediastino anterior. No se observa linfonodos mediastínicos mayores de 10 mm. Esqueleto torácico sin lesiones infiltrativas. Catéter venoso izquierdo con extremo distal en vena cava superior.
IMPRESIÓN: Derrame pleural bilateral leve a izquierda y laminar a derecha.